Hallazgos:
Examen técnicamente adecuado, con buena opacificación de la arteria pulmonar y sus ramas. No se observan defectos de llene en el árbol arterial pulmonar compatibles con trombos. Tronco de la arteria pulmonar de 26 mm de diámetro. Aorta y troncos supraaórticos permeables, de calibre normal, con ateromatosis. Vías venosas centrales de inserción periférica con extremo en vena cava superior. Cámaras cardiacas de tamaño conservado. Calcificaciones coronarias. No se observan linfonodos mediastínicos aumentados de tamaño. Vía aérea central permeable. Tubo traqueal con extremo distal a 38 mm de la carina. Bronquiectasias cilíndricas en todos los lóbulos pulmonares y bronquiectasias quísticas y varicosas en los segmentos basales y lateral y posterior del lóbulo inferior derecho. Vidrio esmerilado difuso en todos los lóbulos pulmonares, con atelectasia en segmentos anteriores de los lóbulos superiores y pequeños focos de condensación en el lóbulo superior izquierdo periféricos. Compromiso del parénquima estimado de forma visual alrededor de 80%. Condensación y nódulos cavitados (2) en segmentos basales derechos de hasta 60 mm, bien delimitados con pared fina, sin niveles líquidos. Quiste aéreo de 8 mm en segmento basal medial derecho. No se observa derrame pleural ni neumotórax. Esqueleto torácico sin lesiones. Tiroides aumentada de tamaño con imágenes nodulares, algunas calcificadas de hasta 7 mm. Sonda de alimentación con extremo distal en estómago.

Impresión:
Examen sin evidencias de tromboembolismo pulmonar. Neumonía multifocal con patrón compatible con COVID-19. Condensación y nódulos pulmonares cavitados en lóbulo inferior derecho indeterminados, podrían ser secuelares o reflejar sobreinfección. Bronquiectasias bilaterales. Ateromatosis aórtica. Bocio multinodular.